Descripción de hallazgos:
Árbol tráqueo-bronquial principal permeable. Opacidades alveolares de tipo vidrio esmerilado parcheadas, periféricas en los segmentos anteriores de los lóbulos superiores. Atenuación en mosaico en lóbulos inferiores, inespecífico. Algunas imágenes quísticas de paredes finas, de 6 mm en el lóbulo medio y 8 mm en el segmento anterior del lóbulo superior izquierdo. Engrosamiento del intersticio axial y septal liso bilateral, de predominio en lóbulos inferiores. Atelectasias subsegmentarias bibasales. Superficies pleurales sin alteraciones. Corazón de tamaño normal. Leve derrame pericárdico. No se identifica linfonodos mediastínicos aumentados de tamaño. Moderada hidroneumoperitoneo. Esqueleto torácico sin lesiones traumáticas ni infiltrativas evidentes. Aumento de tamaño heterogénea del lóbulo tiroideo izquierdo.

Impresión:
Focos parcheados en vidrio esmerilado en lóbulos superiores, que pueden corresponder a patología inflamatoria-infecciosa. Patrón intersticial pulmonar bilateral, sugerente de edema. Moderado hidroneumoperitoneo. Leve derrame pericárdico.